Informe de TC de tórax

Hallazgos:
Aorta ascendente aumentada de calibre, mide 47 mm. Aneurisma sacular del arco aórtico inmediatamente después del origen de la arteria subclavia izquierda. El saco aneurismático mide 4.9 cm. y la boca anastomótica 26 mm. Se encuentra parcialmente trombosado y con calcificaciones en la periferia. El diámetro máximo de la aorta a este nivel es de 60 x 57 mm. No se observa imágenes parietales espontaneamente densas ni flap de disección. Las medidas de la raíz de la aorta son: Anillo valvular: 24 mm. Porción sinusal: 46 mm. Unión sinotubular: 40 mm. Troncos supraaórticos, tronco celíaco, arteria mesentérica superior y arterias renales sin alteraciones en s u origen. Tronco de la arteria pulmonar de calibre normal. Corazón sin cambios. Calcificaciones en arterias coronarias. Linfonodos mediastínicos hiliares de tamaño normal. Vía aérea principal permeable. Ascenso del hemidiafragma derecho. No se observa imágenes de condensación. No se observa derrame pleural ni neumotórax. Hernia diafragmática posterior bilateral con contenido adiposo. Lesiones focales hipodensas hepáticas y renales bilaterales. Nódulo suprarrenal izquierdo de 9 mm, compatible con adenoma.

Impresión:
Control de aneurisma sacular de arco aórtico con diámetro máximo de la aorta a este nivel de 60 x 57 mm. Dilatación de aorta ascendente. Ateromatosis cálcica aórtica y de arterias coronarias.